Descripción de hallazgos: Árbol traqueo-bronquial principal permeable. Leve engrosamiento de paredes bronquiales. Algunas bronquiolectasias cilíndricas en los lóbulos inferiores. Atelectasias subsegmentarias bibasales de predominio a derecha. Imagen quística de 17 mm en el segmento basal anteromedial del LII adyacente a cisura mayor. No se identifica imágenes de condensación. Nódulo calcificado de 4 mm en el segmento basal posterior del LID, sin significado patológico. No se aprecia nódulos sospechosos. Calcificaciones pleurales en el LID. No se observa derrame pleural ni pericárdico. Corazón levemente aumentado de tamaño, por crecimiento de la aurícula izquierda. Grandes vasos mediastínicos de calibre normal. Extensa ateromatosis mixta aortocoronaria y del origen de troncos supraaórticos. No se observa linfonodos mediastínicos aumentados de tamaño. Hemangiomas de cuerpos vertebrales. Resto del esqueleto torácico sin lesiones traumáticas ni infiltrativas evidentes. Hernia hiatal con ascenso de fondo y parte del cuerpo gástrico a mediastino posterior.
Impresión: Calcificaciones pleurales derechas, inespecíficas. Extensa ateromatosis aortocoronaria y de troncos supraaórticos. Hernia hiatal. Pequeñas bronquiectasias de lóbulos inferiores. Cardiomegalia leve.